TC DE TÓRAX
HALLAZGOS: Árbol traqueo-bronquial principal permeable. Ascenso del diafragma. Bandas atelectásicas subsegmentarias bibasales de los lóbulos inferiores mayor a derecha, en el lóbulo medio y língular, asociado a un leve dilatación bronquial. No se observan focos de condensación. Dos nódulos sólidos de 5 mm en el segmento lingular (imagen 141 y 174). Tres nódulos intra cisurales izquierdos, compatible con linfonodos intrapulmonares. Derrame pleural marginal derecho. Corazón de tamaño normal. Superficie pericárdica normal. Ateromatosis coronaria. Grandes vasos mediastínicos de calibre conservado. Placas de ateroma calcificadas aórticas y en los vasos supra aórticos. No se observan linfonodos mediastínicos mayores de 10 mm. Fractura por aplastamiento de T11 y T12. Disminución de altura de la plataforma superior de T10.
IMPRESIÓN: Ascenso del diafragma y atelectasias basales que pueden estar en contexto de un síndrome del pulmón encogido. En el diagnóstico diferencial podría plantearse un tromboembolismo pulmonar. Pequeños nódulos pulmonares inespecíficos. Ateromatosis aórtica y coronaria